Hallazgos: Examen técnicamente adecuado, con buena opacificación de la arteria pulmonar y sus ramas principales. No se observan defectos de llene en el árbol arterial pulmonar compatibles con trombos. Aumento de calibre del tronco de la arteria pulmonar, mide 30 mm de diámetro. Ateromatosis aórtica. Cámaras cardiacas de tamaño conservado, con relación VD/VI < 1. Árbol traqueo-bronquial principal permeable, con algunas secreciones traqueales. Pulmones adecuadamente insuflados, sin imágenes de condensación ni nódulos sospechosos. Engrosamiento de las paredes bronquiales. Leve derrame pleural derecho, asociado a atelectasias subsegmentarias del lóbulo inferior ipsilateral. No se observan linfonodos mediastínicos aumentados de tamaño. Esqueleto torácico sin lesiones traumáticas ni infiltrativas evidentes. Vía venosa central yugular derecha, con extremo distal en vena cava superior.
Impresión diagnóstica: Examen sin evidencias de tromboembolismo pulmonar. Engrosamiento de las paredes bronquiales que puede estar e contexto de enfermedad de la vía aérea. Leve derrame pleural derecho. Escaso derrame pleural izquierdo. Atelectasias subsegmentarias bibasales. Aumento de calibre del tronco de la arteria pulmonar. Ateromatosis aortica.